Hallazgos:
Examen técnicamente adecuado, con buena opacificación de la arteria pulmonar y sus ramas. No se observan defectos de llene en el árbol arterial pulmonar compatibles con trombos. Tronco de la arteria pulmonar de 25 mm de diámetro. Cámaras cardiacas de tamaño conservado, con relación VD/VI < 1. Grandes vasos mediastínicos de calibre y trayecto habitual. calcificaciones aorticas. No se observan linfonodos mediastínicos aumentados de tamaño. Leve derrame pericárdico. Derrame pleural bilateral severo a izquierda, leve a derecha. Atelectasia completa del LII, atelectasia pasiva en los segmentos basales posteriores derechos. Nódulo de 4 mm en LSD ( imagen 138), sin cambios. Sonda enteral cursando por esófago torácico. Catéter venos derecho con extremo distal en vena cava superior. Reservorio en hemitórax derecho con catéter con extremo distal en vena cava superior. Pequeña colección líquida de 13 x 5 mm en el tejido adiposo subcutáneo preesternal de menor tamaño.

Impresión diagnóstica:
Examen sin evidencias de tromboembolismo pulmonar. Derrame pleural bilateral severo a izquierda, leve a derecha. Atelectasia completa del LII Leve derrame pericárdico Resto sin cambios significativos.